Tomografía computada de tórax
Hallazgos: Árbol traqueo bronquial principal permeable, con algunas secreciones en traquea e impactaciones mucosas en vía aérea periférica. Engrosamiento de las paredes bronquiales. Opacidades apicales pulmonares retráctiles de aspecto secuelar en ambos vértices pulmonares y cambios cicatriciales post quirúrgicos en el lóbulo superior derecho, sin variaciones respecto al examen previo. Enfisema centrolobulillar y paraseptal de predominio en lóbulos superiores, algo mayor a izquierda. Pequeños nódulos pulmonares bilaterales sin cambios respecto a examen previo. No se observan focos de condensación ni nuevos nódulos. No se observa derrame pleural. Corazón de tamaño normal. Pericardio sin alteraciones. Grandes vasos mediastínicos de trayecto y calibre normales, permeables. Ateromatosis con calcificaciones parietales de la aorta y sus ramas principales. Algunos linfonodos mediastínicos menores de 10 mm. Linfonodos hiliares de hasta 8 mm. Esqueleto torácico sin evidencia de lesión destructiva.
Impresión diagnóstica: Examen sin variaciones respecto a estudio previo.